TC de tórax
Descripción de hallazgos: Árbol tráqueo-bronquial principal permeable. Pulmones bien insuflados, sin imágenes de condensación. Numerosos nódulos sólidos y sub-sólidos bilaterales de distribución al azar, el mayor de hasta 8 mm en el segmento anterior del LID. No hay derrame pleural. Superficie pleural y pericardio sin alteraciones. Grandes vasos mediastínicos de trayecto y calibre normal. Defectos de llene centrales en la bifurcación de la arteria interlobar derecha, con extensión a ramas segmentarias, compatibles con trombos, en este estudio no angiográfico. No se observa linfonodos mediastínicos aumentados de tamaño. Corazón de tamaño normal. De calcificaciones en los planos valvulares aórticos. No se observan lesiones óseas destructivas en el esqueleto torácico.
Impresión: Nódulos pulmonares bilaterales sugerentes de implantes secundarios. Tromboembolismo pulmonar derecho de aspecto agudo, sin signos de sobrecarga ventricular derecha.